TC DE TÓRAX
HALLAZGOS: Tráquea y bronquios fuentes permeables. Ocupación por contenido hipodenso de bronquios lobares inferiores, con extensión hacia distal. Foco de condensación y atelectasia basal izquierdo. Densidades centrolobulillares y tenues opacidades en vidrio esmerilado peribroncovasculares en lóbulos inferiores y lóbulo medio, asociados a fenómenos atelectásicos y algunas áreas de relleno alveolar en el lóbulo inferior derecho. Leve enfisema paraseptal y centrolobulillar bilateral. Imágenes nodulares centrolobulillares periféricas en los lóbulos superiores menores de 4 mm, posiblemente en relación con hábito tabáquico. Superficies pleurales y pericardio sin alteraciones. Grandes vasos mediastínicos de trayecto y calibre conservados. Ateromatosis cálcica en aorta y troncos supraaórticos. Corazón de tamaño normal. Algunos linfonodos mediastínicos menores de 10 mm. Colelitiasis.
IMPRESIÓN: Foco de condensación y atelectasia basal izquierdo y opacidades centrolobulillares y peribroncovasculares en lóbulo medio y lóbulos inferiores, que impresionan de naturaleza inflamatoria - infecciosa. Ocupación de bronquios lobares inferiores posiblemente por secreciones. Enfisema pulmonar leve. Ateromatosis aórtica y de troncos supraaórticos. Colelitiasis.